TC de tórax

Hallazgos:
Vía aérea principal permeable. Dilatación bronquial cilíndrica en los lóbulos inferiores. Focos de condensación peribroncovasculares periféricos bibasales, ubicados en lóbulo medio y regiones anteromediales de los lóbulos inferiores, asociados a dilatación bronquiolar, con distribución perilobulillar. Finas densidades lineales y en vidrio esmerilado periféricas en los lóbulos superiores. Nódulo de 5 mm en el segmento medial del lóbulo medio. No se observa derrame pleural. Grandes vasos mediastínicos permeables y de calibre normal, con placas de ateroma calcificadas parietales en la aorta. No se observaron adenopatías. Corazón de tamaño normal, calcificaciones en arterias coronarias, no se observa derrame pericárdico. Fractura no desplazada del tercio medio del cuerpo del esternón, con signos de consolidación en evolución. Secuelas de fracturas costales derechas.

Impresión diagnóstica:
Focos de condensación bilaterales, con características de una neumonía organizada. Se sugiere descartar covid. Bronquiectasias en lóbulos inferiores. Ateromatosis aortocoronaria. Fractura esternal en evolución.